Informe de TC de tórax
Hallazgos: Árbol traqueo-bronquial principal permeable. Secreciones traqueales. Tubo endotraqueal a 20 mm de la carina. Pulmones hipoinsuflados, sin imágenes de condensación. Nódulo sólido de bordes irregulares, de 11 mm, en la língula, que no estaba presente en estudio de 2015. Imágenes aisladas enfisema paraseptal y centrolobulillar. Derrame pleural moderado bilateral, mayor a derecha, asociado a atelectasias casi completa de los lóbulos inferiores. Corazón levemente aumentado de tamaño. Pericardio sin alteraciones. Grandes vasos mediastínicos de permeables, de calibre normal. Aorta elongada, de trayecto tortuoso y con placas de ateroma calcificadas en arco y porción descendente. Calcificaciones de arterias coronarias. No se observa linfonodos mediastínicos aumentados de tamaño. Cambios degenerativos de la columna dorsal. Secuelas de fracturas costales posteriores izquierdas. No se observa lesiones óseas destructivas. Sonda de alimentación avanzada a abdomen. Catéter yugular derecho con extremo distal en vena cava superior y catéter yugular izquierdo con extremo distal en vena subclavia izquierda.
Impresión: Derrame pleural bilateral moderado, mayor a derecha, asociado a atelectasias de lóbulos inferiores. Nódulo pulmonar de la língula, de naturaleza indeterminada, no presente en el estudio de 2015. Se sugiere estudio dirigido o control en 3 meses. Ateromatosis aortocoronaria. Mínimo enfisema pulmonar.